TC de tórax

Descripción de hallazgos:
Árbol tráqueo-bronquial principal permeable. Aorta torácica de calibre y trayecto normal. Tronco de la arteria pulmonar de calibre aumentado, mide 32 mm a nivel de la bifurcación. Leve derrame pleural a derecha con atelectasia de segmentos adyacentes. Moderado derrame pleural izquierdo con atelectasia de segmentos adyacentes Neumotórax izquierdo que se estima en aproximadamente 15%. No se observan linfonodos mediastínicos aumentados de tamaño. Corazón de tamaño normal. Sonda enteral avanzada a abdomen Catéter venoso con extremo distal en vena cava superior.

Impresión:
Neumotórax izquierdo. Derrame pleural bilateral, leve a derecha y moderado a izquierda, con atelectasia de segmentos adyacentes. Dilatación del tronco de la arteria pulmonar lo que puede estar en el contexto de hipertensión pulmonar.